HALLAZGOS:
Examen técnicamente adecuado, con buena opacificación de la arteria pulmonar y sus ramas. No se observa defectos de llene en el árbol arterial pulmonar compatibles con trombos. Tronco de la arteria pulmonar de calibre normal, mide 24 mm de diámetro. Cámaras cardiacas de tamaño conservado, con relación VD/VI < 1. Escasas placas ateromatosas en el arco aórtico y aorta descendente. No se observa linfonodos mediastínicos ni hiliares aumentados de tamaño. Superficies pleurales y pericardio sin alteraciones. Árbol traqueo-bronquial principal permeable. Leve dilatación bronquial bilateral. Tubo endotraqueal con extremo distal ubicado 24 mm por sobre la carina. Pulmones sin imágenes de condensación ni nódulos sospechosos. Algunas atelectasias subsegmentarias bibasales. Esqueleto torácico sin lesiones traumáticas ni destructivas. Algunos nódulos calcificados pulmonares bilaterales, benignos. Sonda enteral avanzada a abdomen. Catéter yugular derecho con extremo distal en vena cava superior.

IMPRESIÓN DIAGNÓSTICA:
Examen sin evidencias de tromboembolismo pulmonar. Atelectasias subsegmentarias bibasales. Ateromatosis aórtica. Escasas bronquiectasias bilaterales.